Tomografía computada de tórax
Antecedentes: Examen preoperatorio para revascularización miocárdica y reemplazo valvular mitral.
Descripción de hallazgos: Tráquea y bronquios permeables. Leve engrosamiento bronquial bilateral. Derrame pleural bilateral leve. Engrosamiento de septos interlobulillares de contorno liso en el tercio inferior de ambos pulmones y opacidades en vidrio esmerilado en las regiones posteriores.. Dilatación de aorta ascendente, mide 46 mm en la región tubular. En la región sinusal mide 43 mm, el cayado aórtico 33 mm y de aorta descendente proximal 36 mm. Placas de calcio la pared aórtica en el cayado y escasas en la aorta descendente. La aorta ascendente no se observan placas de calcio. Calcificaciones en arterias coronarias. Arteria pulmonar aumentada de calibre, mide 33 mm. Corazón aumentado de tamaño a expensas de las cavidades izquierdas. Leve cantidad líquido pericárdico. No se observan adenopatías hiliares o mediastínicas. Estructura ósea sin lesiones destructivas. Colelitiasis y cálculos renales como hallazgo incidental.
Impresión diagnóstica: Cardiomegalia. Signos de edema pulmonar. Derrame pleural bilateral leve. Dilatación de aorta ascendente. Aterosclerosis aórtica y coronaria.